TC de tórax
Descripción de hallazgos: Se logra adecuado contraste a nivel de arteria pulmonar y ramas segmentarias. No se observan defectos de llene sugerentes de trombos. Arteria pulmonar a nivel de la bifurcación de calibre normal (2,2 cm). Cámaras cardiacas de tamaño normal, sin desviación de septo y con relación VD/VI menor a 1. Árbol tráqueo-bronquial principal permeable. Grandes vasos mediastínicos de trayecto y calibre normal. Pulmones bien insuflados, sin imágenes de condensación ni nódulos. Bandas bibasales de aspecto cicatricial. En el segmento basal posterior derecho, en relación paravertebral se observa un área reticular con algunas bronquectasias, de aspecto cicatricial. No se observa derrame pleural ni neumotórax. . No se observa linfonodos mediastínicos aumentados de tamaño. Hernia hiatal. Nódulo tiroídeo izquierdo de 19mm.
Impresión diagnóstica: Examen negativo para tromboembolismo pulmonar. Opacidades bibasales de aspecto cicatricial.